Antecedentes:
Tos crónica.

Hallazgos:
Dilatación bronquial cilíndrica bilateral en los lóbulos inferiores. También se observa leve dilatación bronquial en el lóbulo medio y língula. En el lóbulo inferior derecho se observan algunas opacidades lineales y aumento atenuación en vidrio esmerilado peribronquial hacia la regiones posteriores y mediales. Similares hallazgos se observan en el lóbulo inferior izquierdo, de menor cuantía. No se observan focos de condensación ni nódulos sospechosos. No se observa derrame pleural. Placa pleural aislada en el hemitórax derecho. Aorta ascendente y levemente dilatada en la región tubular, mide hasta 41 mm. Aorta descendente de calibre conservado, mide 26 mm. Placas de ateroma en la pared aórtica y arterias coronarias. Arteria pulmonar de calibre conservado. Corazón de tamaño normal. No se observan adenopatías mediastínicas o hiliares. Linfonodos cervicales inferiores y axilares normales. Tiroides levemente aumentada de volumen. Estructura ósea sin lesiones destructivas o infiltrativas.

Impresión diagnóstica:
Bronquiectasias cilíndricas basales bilaterales. Leves cambios inflamatorios de la vía aérea distal y peribronquiales basales. Leve dilatación de aorta ascendente. Aterosclerosis aórtica y coronaria. Bocio leve.